TC de tórax
Antecedentes: OBS EPD, Sindrome de sobreposición, esclerodermia + dermatomiositis.
Hallazgos: Árbol traqueobronquial principal permeable con engrosamiento parietal. Traqueocele postero lateral derecho. Bronquiectasias quísticas en lóbulo medio y língula. Discretas opacidades en vidrio esmerilado de predominio en lóbulos inferiores, algunas de distribución centrolobulillar. Superficies pleurales y pericárdicas sin alteraciones. Grandes vasos mediastínicos de trayecto y calibre normales, algunas placas ateromatosas del arco aórtico. No se identifican adenopatías hiliares ni mediastínicas. Corazón de tamaño normal. Nódulo tiroideo izquierdo de 8 mm. Leve dilatación del esófago.
Impresión: Bronquiectasias quísticas en lóbulo medio y língula. Discretas opacidades en vidrio esmerilado centrolobulillares, posiblemente reflejando compromiso inflamatorio de via aérea periférica. Nódulo tiroideo izquierdo se sugiere complementar con ecografía de tiroides.